Tomografía computada de tórax
Hallazgos: Aorta torácica permeable, no se observa flap de disección ni hematoma intramural, tampoco cambios inflamatorios perivasculares. Extensas placas de ateroma parcialmente calcificadas parietales en la aorta. Raíz aórtica de calibre normal. Dilatación de la aorta ascendente hasta 45 mm. El arco aórtico también se encuentra dilatado y presenta un gran aneurisma distal, hacia superior izquierdo, parcialmente trombosado, que mide aproximadamente 9,8 cm y corresponde a la lesión descrita en la radiografía contemporánea. Esta lesión no presenta extravasación del medio de contraste ni cambios del tejido adiposo adyacente. Troncos supraaórticos, tronco celíaco, arteria mesentérica superior y arterias renales permeables, con algunas placas calcificadas. Tronco arterial pulmonar permeable, así como sus ramas, de calibre conservado. Corazón de tamaño normal, con leve aumento de grosor de la pared ventricular izquierda. Calcificaciones coronarias y en los planos valvulares aórtico y mitral. No se observa derrame pericárdico, tampoco derrame pleural. Linfonodo prevascular de 10 mm. Vía aérea principal permeable. Dilataciones bronquiales cilíndricas en lóbulos superior derecho, medio, língula y lóbulos inferiores. No se observa focos de condensación. Pequeño nódulo pulmonar de 3 mm en el segmento basal lateral del lóbulo inferior izquierdo. No se observa nódulos de morfología sospechosa. Algunas bandas parenquimatosas periféricas bibasales. Trazas de enfisema centrolobulillar. Sin lesiones óseas de carácter agresivo. Cambios degenerativos vertebrales multisegmentarios, con anterolistesis de C7. Quistes renales bilaterales.
Impresión: Aneurisma del arco aórtico distal, según lo descrito. Dilatación de aorta ascendente. Ateromatosis aortocoronaria. Bronquiectasias bilaterales.